TC de tórax

Hallazgos:
Examen técnicamente adecuado, con buena opacificación de la arteria pulmonar y sus ramas. Aorta torácica de calibre y trayecto conservados en todos sus segmentos torácicos y abdominales visibles, a modo de ejemplo la aorta ascendente mide 33 mm de diámetro. No se identifican imágenes sugerentes de flap de disección, hematoma intramural aórtico ni úlceras penetrantes que sugieran un síndrome aórtico agudo. Grandes vasos mediastínicos de trayecto y calibre normal. Tronco de la arteria pulmonar de 23 mm de diámetro. Corazón de tamaño normal. Con relación VD/ VI menor a 1. No se observan linfonodos mediastínicos aumentados de tamaño. No se identifica derrame pleural ni pericárdico. Árbol traqueo-bronquial principal permeable. Pulmones adecuadamente insuflados, sin imágenes de condensación ni nódulos pulmonares mayores de 5 mm de diámetro de aspecto sospechoso. Atelectasias segmentarias en ambos lóbulos inferiores. Esqueleto torácico sin lesiones traumáticas ni destructivas. En los segmentos visibles del abdomen destaca leve aerobilia de predominio en el lóbulo izquierdo. Vesícula biliar no visualizada, clips quirúrgicos en lecho vesicular. Quistes renales izquierdos de aspecto simple el más grande de ellos de 17 mm de diámetro en tercio medio.

Impresión diagnóstica:
Examen sin hallazgos sugerentes de síndrome aórtico agudo. Atelectasias segmentarias en ambos lóbulos inferiores. Leve aerobilia, se sugiere correlacionar clínicamente probablemente post-instrumentalización. Quistes renales izquierdos de aspecto simple, Bosniak 1.